TC de tórax

Hallazgos:
Árbol traqueo-bronquial principal permeable. Pulmones adecuadamente insuflados, sin imágenes de nódulos sospechosos. Focos parcheados de opacidades en vidrio esmerilado en todos los lóbulos pulmonares, algo mayores a derecha, asociados a leve engrosamiento septal con patrón en empedrado. No se observan condensaciones pulmonares. Superficies pleurales y pericardio sin alteraciones. Corazón de tamaño normal. Grandes vasos mediastínicos de trayecto y calibre normales. Ateromatosis calcificada aórtica. No se observan linfonodos mediastínicos ni axilares aumentados de tamaño. Esqueleto torácico sin lesiones infiltrativas. Cambios degenerativos de la columna dorsal.

Impresión:
Hallazgos tomográficos altamente sugerentes de neumonía por COVID-19. Ateromatosis calcificada aórtica.